Informe de TC de tórax
Antecedentes clínicos: Neoplasia gástrica. Etapificación.
Hallazgos: Tráquea y bronquios permeables. No se observan focos de condensación o nódulos sospechosos. No se observa derrame pleural. Aorta torácica y arteria pulmonar de calibre conservado. Corazón de tamaño normal. No se observan adenopatías hiliares o mediastínicas. Linfonodos cervicales inferiores y axilares normales. No estructura ósea sin lesiones destructivas o infiltrativas.
Impresión: Examen sin hallazgos sugerentes de diseminación en el tórax.